TOMOGRAFÍA COMPUTADA DE TÓRAX
HALLAZGOS: Árbol tráqueo-bronquial principal permeable. Pulmones hipoinsuflados. Ascenso del hemidiafragma derecho. Condensación en el lóbulo superior e inferior derecho de predominio periférico, asociado a áreas de vidrio esmerilado en el lóbulo superior que rodean el foco principal de condensación. Condensación en segmentos basales del LII particularmente basal lateral y posterior. Escasas opacidades de relleno alveolar en la língula. Atelectasia del lóbulo medio. No se observa derrame pleural. La aorta ascendente mide 36 mm y la aorta descendente 31 mm. El tronco de la arteria pulmonar mide 34 mm. Calcificaciones parietales de la aorta y arterias coronarias. No se observa linfonodos mediastínicos aumentados de tamaño. Corazón levemente aumentado de tamaño.
IMPRESIÓN: Focos de condensación multifocal mayor a derecha compatible con neumonia. Atelectasia pasiva del lóbulo medio. Aumento de calibre del tronco de la pulmonar.